DESCRIPCIÓN DE HALLAZGOS:
Árbol traqueo bronquial principal permeable. En el parénquima pulmonar no observo nódulos, áreas de condensación ni signos de compromiso intersticial. No observo adenopatías mediastínicas. Aorta, arteria pulmonar de calibre y trayecto normal. Corazón de tamaño normal. No alteraciones pericárdicas. Hernia de Bochdalek a izquierda, de contenido adiposo.

IMPRESIÓN:
Sin hallazgos de significado patológico actual.